TC de tórax

Descripción de hallazgos:
Árbol traqueobronquial principal permeable. Foco de condensación subsegmentario en el segmento basal lateral del lóbulo inferior derecho y en el segmento basal ántero-medial del lóbulo inferior izquierdo. Pequeño foco de condensación lobulillar en el segmento ápico-posterior del lóbulo superior izquierdo con algunas densidades centrolobulillares en el parénquima adyacente. Discreto aumento de grosor de las paredes bronquiales en ambos pulmones. Pequeño nódulo calcificado de aspecto residual en el lóbulo inferior izquierdo. Calcificaciones en las paredes aórticas y en arterias coronarias. En mediastino se observan algunos linfonodos paratraqueales y subcarinales, algunos de ellos calcificados. También se observan ganglios calcificados en el hilio izquierdo. Cámaras cardiacas de tamaño normal.

Impresión:
Imágenes compatibles con pequeños focos neumónicos en los segmentos mencionados.